Hallazgos:
Cánula de traquostomía bien posicionada. Moderada cuantía de secreciones en tráquea distal y bronquio fuente izquierdo no oclusivas, con permeabilidad del árbol bronquial distal. Engrosamiento bronquial difuso bilteral. Bronquiectasias de predominio a derecha. Disminución de tamaño de la cavitación del foco de condensación del LSD. Los otros focos de condensación más pequeños y nodulares en LM, língula y LID persisten de similar tamaño y distribución. Han aparecido pequeños focos de condensación en la periferia del segmento anterior del LSI. También se ha agregado engrosamiento septal liso de predominio superior y tenue vidrio esmerilado difuso bilateral. Ha aumentado el derrame pleural derecho, actualmente de bordes convexos y realce de las hojas con el contraste, como signos de organización. Aumento de tamaño de las adenopatías cervicales bajas, paratraqueales superior e inferior derechas, subcarinales de hasta 20 mm. Dilatación de las cámaras cardíacas, de predominio a derecha y AI. No se observa derrame pericárdico. Persiste la dilatación del tronco de la arteria pulmonar, de 34 mm, sin cambios. Ateromatosis aortocoronaria y origen de tronco braquicefálico derecho. Dudoso defecto de llene en la porción visible de la vena axilar izquierda, asociada a aumento de atenuación del tejido adiposo adyacente. Se ha retirado el catéter venoso derecho de inserción periférica y se ha instalado uno yugular derecho con extremo distal en vena cava superior. Sonda enteral con extremo distal infradiafragmático. Bocio tiroideo nodular, sin cambios. Esqueleto torácico sin lesiones agresivas.

Impresión:
Ha aparecido cardiomegalia de predominio derecho asociada a signos de congestión pulmonar. Aumento del derrame pleural derecho, actualmente de moderada cuantía y con signos de loculación. Reaparición de leve derrame pleural izquierdo. Disminución del tamaño de la cavitación del segmento apical del LSD. Persistencia de los focos de condensación más pequeños y aparición de nuevos en el LSI. Amento de tamaño de las adenopatías cervicales bajas y mediastínicas de aspecto reactivo. Dudoso defecto de llene en segmento visible de la vena axilar izquierda que se sugiere evaluar en forma dirigida con ecotomografía doppler venoso.